Tomografía computada de tórax
Descripción de hallazgos: Árbol traqueo-bronquial principal permeable, con secreciones mucosas en la tráquea y bronquios principales. Tubo traqueal a 50 mm de la carina. Se observa re-expansión de las atelectasias de los lóbulos inferiores, identificándose atelectasias subsegmentarias bibasales y focos de relleno alveolar peribroncovasculares en el lóbulo inferior izquierdo. Disminución del derrame pleural izquierdo, actualmente de escasa cuantía, con catéter de drenaje multipropósito con extremo distal en la periferia del lóbulo inferior. Leve aumento del derrame a derecha. Corazón de tamaño normal. Calcificación de arterias coronarias. Grandes vasos mediastínicos de trayecto y calibre normal. Ateromatosis calcificada de la aorta. Importante disminución del neumomediastino, actualmente de leve cuantía circundando el esófago, sin evidencia de colecciones adyacentes. No se observa linfonodos mediastínicos aumentados de tamaño. Linfonodos mediastínicos e hiliares derechos calcificados. Catéter venoso derecho, con extremo distal en vena cava superior. Lesiones osteolíticas que comprometen el arco posterior de la séptima costilla derecha, el anterior de la sexta y séptima costilla izquierdas y de la apófisis transversaderecha de L2, sin cambios. Resolución del enfisema de partes blandas en la región cervical. Signos de edema del tejido adiposo subcutáneo de la pared toracoabdominal.
Impresión: Control de neumomediastino, de considerable menor magnitud que en estudio previo, sin evidencia de colecciones. Focos de relleno alveolar en el lóbulo inferior izquierdo. Derrame pleural bilateral, mayor a derecha. Lesiones osteolíticas costales y vertebral lumbar, sugerentes de implantes secundarios, sin cambios.